TC de tórax

Antecedentes:
Cáncer de colon operado + resección de metástasis pulmonares. Se compara con exámenes previos, última tomografía de tórax del noviembre de 2016.

Hallazgos:
Vía aérea principal permeable. Los pequeños nódulos pulmonares bilaterales de distribución aleatoria permanecen estables en número y tamaño, aunque de leve mayor densidad. Cambios postquirúrgicos en el lóbulo inferior derecho, por resección de opacidad focal descrita en examen previo, que se agregan a los cambios quirúrgicos anteriores. Derrame pleural laminar derecho. Grandes vasos mediastínicos permeables y de calibre conservado. Calcificaciones parietales aórticas. Corazón con aumento de tamaño de las cámaras izquierdas. Leve cantidad de líquido pericárdico. No se observa adenopatías mediastínicas o hiliares. Pequeña hernia hiatal por deslizamiento. Reservorio en hemitórax izquierdo, con extremo distal de catéter en vena innominada. Esqueleto torácico sin lesiones de tipo infiltrativo. Secuelas de fracturas costales derechas.

Impresión:
Aparición de nódulo sólido en el lóbulo medio. Pequeños nódulos pulmonares bilaterales estables en tamaño. Nuevos cambios postquirúrgicos en el lóbulo inferior derecho. Ateromatosis aórtica. Cardiomegalia. Hernia hiatal.